TC DE TÓRAX

HALLAZGOS:
Tráquea permeable. La masa heterogénea del hemitórax derecho ha aumentado significativamente de tamaño y actualmente mide 17,5 x 12 cm en sus mayores dimensiones en el plano axial, medido a la altura de la vena pulmonar inferior izquierda, determina compresión anterior del bronquio fuente derecho, de la vena pulmonar inferior derecha y de la vena cava inferior y mayor compresión de las cámaras cardíacas. También ha aumentado su extensión caudal, determinando compresión del lóbulo hepático derecho. Derrame pleural derecho leve. Atelectasia de gran parte del pulmón derecho, persistiendo ventilado parte del lóbulo superior y la periferia del lóbulo medio. Ha aparecido un nódulo sólido de 8 mm en el segmento basal anteromedial del lóbulo inferior izquierdo (imagen 228) y aumentada de tamaño un nódulo adyacente al plano de sutura del lóbulo superior izquierdo, de 4+ 6 mm. No se observan linfonodos mediastínicos menores de 10 mm. Reservorio quimioterapia en región pectoral antero derecha, con extremo distal de catéter en aurícula derecha. No se observa lesiones óseas infiltrativas. Resto sin cambios significativos.

IMPRESIÓN DIAGNÓSTICA:
Significativo aumento de tamaño de la masa del hemitórax derecho. Aumento del número y tamaño de los nódulos pulmonares izquierdos.